Tomografía computada de tórax

Hallazgos:
Examen técnicamente adecuado, con buena opacificación de la arteria pulmonar y sus ramas. No se observan defectos de llene en el árbol arterial pulmonar compatibles con trombos. Tronco de la arteria pulmonar de 23 mm de diámetro. Cámaras cardiacas de tamaño conservado, con relación VD/VI < 1. Grandes vasos mediastínicos sin alteraciones. Restos de tejido tímico en el mediastino anterior. No se observan linfonodos mediastínicos aumentados de tamaño. No se observa derrame pleural. Pericardio sin alteraciones. Árbol traqueo-bronquial principal permeable. No se identifican imágenes de condensación ni nódulos pulmonares mayores de 5 mm. Finas bandas atelectásicas subsegmentarias bibasales. Esqueleto torácico sin lesiones.

Impresión:
Examen sin evidencias de tromboembolismo pulmonar. Finas bandas atelectásicas subsegmentarias bibasales.